Informe de TC de tórax
Hallazgos: Árbol tráqueo-bronquial principal permeable. Ocupación por contenido hipodenso de bronquios segmentarios y subsegmentarios del lóbulo inferior izquierdo, posiblemente secreciones. Pequeño foco de relleno alveolar peribroncovascular en el segmento basal posterior del lóbulo inferior derecho, no presente en examen previo. Tenues opacidades en vidrio esmerilado peribroncovasculares en el segmento basal posterior del lóbulo inferior izquierdo. No se observan nódulos pulmonares mayores de 4 mm. Superficies pleurales y pericardio sin alteraciones. Corazón de tamaño normal. Grandes vasos mediastínicos de trayecto y calibre normales. No se observan linfonodos mediastínicos aumentados de tamaño. Esqueleto torácico sin evidencias de lesión ósea destructiva. Catéter reservorio de quimioterapia subcutáneo subclavio izquierdo con su extremo distal en la vena cava superior.
Impresión diagnóstica: Pequeño foco de relleno alveolar basal derecho y opacidades en vidrio esmerilado basales izquierdas, posiblemente de origen inflamatorio-infeccioso.